Tomografía computada de tórax
Hallazgos: Árbol tráqueo-bronquial principal permeable. Patrón reticular de predominio subpleural y con gradiente ápico-basal, asociado a engrosamiento septal, bronquiectasias y bronquiolectasias por tracción y escasas áreas de panalización en segmentos superiores de los lóbulos inferiores. No se observan focos de condensación. Algunas opacidades de relleno alveolar de distribución en parche, bilateral. No se observa derrame pleural. Pericardio sin alteraciones. Corazón de tamaño normal. Grandes vasos mediastínicos de calibre y trayecto normales. Placas calcificadas aórticas, en troncos supraaórticos y arterias coronarias. Linfonodos paraaórticos, subaórticos, paratraqueales inferiores bilaterales aumentados de tamaño de hasta 11 mm. Cambios degenerativos en los cuerpos vertebrales dorsales bajos.
Impresión diagnóstica: Enfermedad pulmonar difusa con fibrosis con patrón de posible UIP. Opacidades de relleno alveolar bilateral que pueden ser de origen inflamatorio-infeccioso. Ateromatosis aórtica y coronaria.